Hallazgos:
Examen técnicamente adecuado, con buena opacificación de la arteria pulmonar y sus ramas. No se observan defectos de llene en el árbol arterial pulmonar compatibles con trombos. Tronco de la arteria pulmonar de 31 mm de diámetro. Cámaras cardiacas aumentadas de tamaño, con relación VD/VI < 1. La arteria carotida comun izquierda se origina del tronco braquiocefalico derecho, como variante anatomica. Ateromatosis cálcica de aorta y troncos supra-aórticos. No se observa derrame pleural. Derrame pericardico laminar. Numerosas adenopatias mediastínicas en relacion a los grupos paratraqueales inferiores bilaterales, para-aorticas, subcarinales y pericardio-frenicas de hasta 15 mm. Adenopatias hiliares bilaterales. Árbol traqueo-bronquial principal permeable. Foco de condensación-atelectasia basal derecho. Atelectasia basal izquierda. Opacidades centrolobulillares bilaterales de predominio en el lobulo superior derecho. Nodulo pulmonar sólido en el segmento anterior del LSI, de 3 mm (Imagen 107) Esqueleto torácico sin lesiones traumáticas ni infiltrativas evidentes.

Impresión diagnóstica:
Examen sin evidencias de tromboembolismo pulmonar. Aumento del calibre del tronco de la arteria pulmonar que puede estar en el contexto de hipertension pulmonar. Adenopatias mediastinicas e hiliares bilaterales. Foco de condensacion y atelectasia basal derecho, posiblemente de origen inflamatorio-infeccioso. Debido al extenso compromiso adenopático se sugiere controlar. Opacidades centrolobulillares, inespecíficas, posiblemente en contexto inflamatorio-infeccioso. Nódulo pulmonar izquierdo de naturaleza indeterminada. Ateromatosis cálcica de aorta y troncos supra-aórticos.